Tomografía computada de tórax
Hallazgos: Árbol traqueo-bronquial principal permeable, con escasas secreciónes mucosas. Engrosamiento parietal bronquial con algunos tapones mucoso más acentuados en el LSD y LII. Nódulos sólidos en el LSD de 5 mm (imagen 82) y otro de 2 mm (imagen 63). Granulomas calcificados de hasta 3 mm en el LSD y segmento superior del LID. Tenues opacidades parchadas en vidrio esmerilado en el lóbulo inferior izquierdo y en menor medida en el segmento apicoposterior del LSI. Se asocia a engrosamiento septal liso en el LII. Atelectasia del segmento basal posterior del LII, determinada por hernia diafragmática posteromedial, con ascenso parcial del riñón y de tejido adiposo ipsilateral, sin signos de complicación. Atelectasias subsegmentarias basales izquierdas. No se observa derrame pleural ni neumotórax. Corazón de tamaño normal. Ateromatosis cálcica de las arterias coronarias. Grandes vasos mediastínicos de trayecto y calibre normales. Extensas calcificaciones parietales de la aorta ascendente, arco aórtico, vasos supraaórticos y aorta descendente. No se observan linfonodos mediastínicos aumentados de tamaño. Leve espondilosis dorsal. Esqueleto torácico sin lesiones traumáticas ni de aspecto agresivo. Hernia hiatal por deslizamiento.
Impresión diagnóstica: Opacidades en vidrio esmerilado en el lóbulo inferior izquierdo y menor medida del LSI, que puede estar en el contexto inflamatorio-infeccioso. Engrosamiento bronquial sugerente de enfermedad de la vía aérea. Nódulos sólidos en el LSD, de naturaleza indeterminada. Extensa ateromatosis aortocoronaria y de los vasos supraaórticos. Hernia de Bochdalek izquierda, que determina atelectasia del segmento basal posterior del LID. Hernia hiatal sin signos de complicación. Espondilosis dorsal.